TC de tórax
Hallazgos: Árbol traqueo-bronquial principal permeable. Pequeño traqueocele posterolateral derecho. Pulmones sin imágenes de condensación ni nódulos mayores de 3 mm. No se observan linfonodos mediastínicos aumentados de tamaño. Corazón de tamaño normal. Grandes vasos mediastínicos de trayecto y calibre conservado. Superficies pleurales y pericárdica sin alteraciones. Esqueleto torácico sin lesiones destructivas.
Impresión: Examen sin evidencias de diseminación torácica de primario conocido.